TC de tórax
Hallazgos: Pulmones hipoinsuflados. Árbol tráqueo-bronquial principal permeable, impactación mucosa en bronquio principal derecho y en el bronquio para el lóbulo inferior derecho. Grandes vasos mediastínicos de trayecto y calibre normal. Calcificaciones parietales aorticas. Densidades en vidrio esmerilado en ambos lóbulos inferior derecho y lóbulo medio. Bandas atelectásicas subsegmentarias basales izquierdas. No se observa derrame pleural. Linfonodos mediastínicos e hiliares calcificados, de predominio en hilio derecho. Corazón de tamaño normal. Cambios degenerativos de la columna dorsal. Gran hernia hiatal por deslizamiento. Nodulo suprarenal izquierdo de 22 mm. con un area adiposa macroscopica.
Impresión: Opacidades pulmonares bilaterales de predominio a derecha, más probablemente secundarias a cuadro infeccioso. Linfonodos pulmonares calcificados, sugerente de enfermedad granulomatosa antigua, posiblemente TBC. Impactación mucosa bronquial en LID. Hernia hiatal. Nódulo suprarrenal izquierdo sugerente de mielolipoma.